Hallazgos: Árbol traqueo-bronquial principal permeable. Leve engrosamiento de las paredes bronquiales. Sin imágenes de condensación. Múltiples nódulos pulmonares calcificados bilaterales de hasta 4 mm, benignos. Engrosamiento del intersticio periférico y leve retículo, de distribución periférica y bilateral, sin claro gradiente ápico-basal. Algunas imágenes de dilatación bronquiolar periférica posterior. No se observa panalización. Atelectasia subsegmentaria en segmento anterior del LSD. Superficies pleural y pericárdica sin alteraciones. Corazón de tamaño normal. Grandes vasos mediastínicos de calibre y trayecto normales. Ateromatosis calcificada de la aorta. No se observa linfonodos mediastínicos aumentados de tamaño. Esqueleto torácico sin lesiones destructivas ni infiltrativas.
Impresión: Examen sin evidencias de diseminación torácica. Signos de enfermedad pulmonar intersticial inicial.